TC DE TÓRAX

HALLAZGOS:
Vía aérea principal permeable. El parénquima pulmonar presenta extensas áreas de panalización, asociado bronquiectasias y bronquiolectasias por tracción y opacidades reticulares, de predominio periférico y basal en forma bilateral. Foco de condensación en segmento apical del lóbulo superior derecho con cavitación de contorno interno lobulado comunicada a bronquio subsegmentario posterior. No se observa derrame pleural ni neumotórax. Grandes vasos mediastínicos de trayecto normal. El tronco de la arteria pulmonar se encuentra aumentado de calibre, mide 31 mm. La relación arteria pulmonar /aorta ascendente es mayor a 1. Corazón de tamaño normal, con calcificaciones del plano valvular mitral. Linfonodos mediastínicos aumentados de tamaño, hasta 12 mm a nivel subaórtico, paratraqueal derecho y prevascular.

IMPRESIÓN DIAGNÓSTICA:
Enfermedad pulmonar difusa con extensa fibrosis, con patrón compatible con UIP. Foco de condensación cavitado del lóbulo superior derecho. En el diagnóstico diferencial considerar neumonia vs neoplasia. Adenopatías mediastínicas. Aumento de calibre de la arteria pulmonar, que pudiera traducir hipertensión pulmonar